Descripción de hallazgos:
Árbol traqueo-bronquial principal permeable. Cicatrices quirúrgicas con material de sutura en ambos pulmones. Nódulo sólido en lóbulo medio (imagen 100) de 7 mm de diámetro. Nódulo subpleural en segmento anterior de lóbulo inferior derecho (imagen 201) de 5 mm de diámetro. Nódulo apical de lóbulo superior derecho de 2 mm (imagen 64). Parénquima pulmonar sin imágenes de condensación. Corazón de tamaño normal. Grandes vasos mediastínicos de calibre y trayecto conservados. No se observa linfonodos mediastínicos mayores a 10 mm. Pequeñas imágenes cistoídeas en cuerpos vertebrales dorsales, que no han variado respecto estudio del 2013. Cambios postquirúrgicos conocidos en la región cervical izquierda. No se visualiza la vena yugular izquierdo.

Impresión:
Nódulos pulmonares en hemitórax derecho. Cambios post quirúrgicos en ambos pulmones.